TC DE TÓRAX

HALLAZGOS:
No se observa paso de contraste en la vena subclavia izquierda y es marginal en el tronco venoso. La vena cava superior inmediatamente adyacente al extremo del catéter tiene un trombo que se extiende hacia el tronco venoso braquicefalico. La vena cava superior distal muestra realce periférico con el medio de contraste y se encuentra adyacente a un grupo de adenopatías mediastínicas, con aspecto de una invasión venosa. Múltiples colaterales venosas de la mamaria interna, perivertebrales, y hacia el sistema acigos-hemi acigos alcanzando la vena cava inferior. Tráquea y bronquios principales permeables, el bronquio fuente izquierdo estenótico, oclusión de los bronquios lobares superior e inferior a izquierda. Nódulos pulmonares metastáticos bilaterales, los de mayor tamaño corresponden a un nódulo basal posterior izquierdo de 16 mm y medial del lóbulo medio de 15 mm. Derrame pleural derecho moderado a severo e izquierdo leve, sin evidente realce de las hojas pleurales. Aorta torácica y arteria pulmonar de calibre normal, vena cava inferior permeable y de calibre normal. Corazón de tamaño normal. Derrame pericárdico leve. Edema del tejido adiposo subcutáneo del hemitórax superior y tejido adiposo mediastínico. Proliferación infiltrativa con densidad de partes blandas que rodea la tráquea, ambos bronquios principales y los hilios pulmonares, compatible con invasión neoplásica mediastínica. Masa pulmonar infiltrativa del segmento basal anterior del lóbulo inferior izquierdo, y masas de partes blandas del segmento anterior del lóbulo superior izquierdo. En los cortes abdominales se advierten múltiples adenopatías periaórticas e interaortocavas.

IMPRESIÓN DIAGNÓSTICA:
Neoplasia pulmonar avanzada. Hallazgos de invasión tumoral y trombosis de la vena cava superior. Trombosis de aspecto crónico de la vena subclavia izquierda. Circulación colateral. Derrame pleural moderado a derecha y leve a izquierda. Derrame pericárdico.